TC de tórax
Hallazgos: Tráquea y bronquios principales permeables. Han desparecido los pequeños nodulos lingulares y el nodulo del segmento posterior del lobulo superior derecho. Persiste un nodulo de 2 mm perihiliar en el plano cisural a derecha, sin cambios . Grandes vasos mediastínicos permeables, discreta ectasia de la aorta ascendente que alcanza 4.3 cm. Corazón de tamaño normal. No hay derrame pericárdico. No se observa adenopatías mediastínicas.
Impresión: Contro de Ca de colon. Desaparición de pequeños nodulos en los segmentos mencionados y estabilidad de uno perihiliar derecho.